INFORME DE TC DE TÓRAX

HALLAZGOS:
Árbol traqueo-bronquial principal permeable. Severo derrame pleural derecho con realce lineal difuso de las hojas pleurales y burbujas de gas en su aspecto más caudal cercano al sitio de drenaje percutáneo. Catéter pigtail basal derecho. Atelectasia parcial del lóbulo superior derecho, y total del lóbulo medio e inferior. Corazón de tamaño normal. Pericardio sin alteraciones. Ateromatosis cálcica de arterias coronarias. Grandes vasos mediastínicos de trayecto y calibre normales. Tronco de la arteria pulmonar mide 29 mm. Ateromatosis cálcica aortica y tronco supraaórticos. Linfonodos mediastínicos paratraqueales derechos de hasta 7 mm. Linfonodos cervicales inferiores bilaterales de hasta 6 mm. Esqueleto torácico sin lesiones traumáticas ni infiltrativas evidentes. Nódulo hipodenso en lóbulo tiroideo izquierdo de 9 mm. En las imágenes de abdomen superior destaca una lesión hipovascular del lóbulo izquierdo del hígado, imágenes de drenajes biliares y presencia de aerobilia.

IMPRESIÓN:
Severo derrame pleural derecho organizado. Catéter pigtail basal derecho bien posicionado. Atelectasia parcial del lóbulo superior derecho, y total del lóbulo medio e inferior. Ateromatosis aorto coronaria. Nódulo tiroideo izquierdo.